Tomografía computada de tórax

Descripción de hallazgos:
Vía aérea principal permeable, con engrosamiento de sus paredes e impactaciones mucosas en bronquio fuente derecho y bronquios distales especialmente en lóbulos inferiores.. Atelectasia parcial del lóbulo inferior derecho y atelectasias subsegmentarias basales izquierdas. Moderado enfisema pulmonar de predominio centrolobulillar. No se identifica nódulos pulmonares sospechosos. Pequeño nódulo calcificado en lóbulo inferior izquierdo, benigno. No se observa derrame pleural. Superficies pleurales lisas. Grandes vasos mediastínicos de calibre conservado, la aorta presenta extensas placas ateromatosas parcialmente calcificadas, varias de superficie irregular, destacando placas en la aorta ascendente distal y en el arco. Oclusión completa del origen de la arteria subclavia izquierda por una placa ateromatosa de predominio hipodenso, de una longitud aproximada de 13 mm. Corazón de tamaño normal. No se observa derrame pericárdico. Calcificaciones coronarias. Linfonodos mediastínicos de tamaño normal. No se observa adenopatías hiliares ni axilares. Imagen con densidad metálica en la región axilar izquierda, inespecífica. Esqueleto torácico sin lesiones infiltrativas. Cálculos en el lumen vesicular. Foco de adelgazamiento del parénquima renal a izquierda, de aspecto cicatricial.

Impresión:
Enfisema pulmonar moderado. Atelectasia parcial del lóbulo inferior derecho. Extensa ateromatosis cálcica aortocoronaria, con placas de aspecto vulnerable aórticas y oclusión completa del origen de la arteria subclavia izquierda. Colelitiasis.